TC de tórax
Hallazgos: Examen técnicamente limitado por artefacto de movimiento, con adecuada opacificación de la arteria pulmonar y sus ramas. No se observan defectos de llene en el árbol arterial pulmonar compatibles con trombos. Tronco de la arteria pulmonar de 28 mm de diámetro. Cámaras cardiacas de tamaño conservado, con relación VD/VI < 1. Grandes vasos mediastínicos sin alteraciones. Aumento del número de linfonodos mediastínicos, la mayor de ellas en situación paraesofágica derecha que mide 13 mm en su eje mayor. Superficies pleurales y pericardio sin alteraciones. Árbol traqueo-bronquial principal permeable con tubo endotraqueal a 5 cm de la carina. Extenso compromiso en patrón de vidrio esmerilado que afecta ambos campos pulmonares asociado a condensaciones y bronquiectasias bibasales y algunas áreas de panalización de predominio en lóbulo superior derecho y língula. Esqueleto torácico sin lesiones. Sonda nasoenteral con extremo en estómago.
Impresión: Examen sin evidencias de tromboembolismo pulmonar. Focos de condensaciones bibasales compatibles con proceso neumónico. Signos de enfermedad intersticial difusa con elementos de fibrosis sin patrón consistente con UIP.